Hallazgos:
Tráquea y bronquios principales permeables. Parénquima pulmonar moderadamente insuflado, presentando opacidad hipo ventilatoria basal posterior. No observo foco de condensación. No observo derrame pleural ni pericárdico. Corazón de tamaño global conservado. Vasos mediastino sin alteraciones en estudio no contrastado, salvo leve calcificación aórtica. Catéter venoso derecho con extremo en unión cavo atrial inferior. El tronco venoso Innominado izquierdo presenta calcificaciones parietales de aspecto residual, que se continúa con una imagen sugerente de fragmento de catéter en vena cava superior. No observo colecciones ni cambios inflamatorios mediastínicos.

Impresión diagnóstica:
Calcificación residuales y aparente fragmento de catéter en la vena cava superior - vena innominada izquierda. Leve ateromatosis cálcica aórtica. Fenómenos hipoventilatorios en las bases pulmonares.